Hallazgos:
Árbol tráqueo-bronquial principal permeable. Grandes vasos mediastínicos de trayecto y calibre normal. Pulmones bien insuflados, sin sombras de condensación Bandas atelectásicas basales izquierdas. No se identifican nódulos No se observa derrame pleural. No se observa linfonodos mediastínicos mayores de 10 mm. Corazón de tamaño normal.

Impresión:
Examen sin hallazgos sugerentes compromiso secundario intratorácico.